DESCRIPCIÓN DE HALLAZGOS: Adecuado contraste de la arteria pulmonar y sus ramas principales. No se observa defectos de llene sugerentes de trombos. Tronco arterial pulmonar de calibre normal. Aumento de tamaño del VI. Relación VD/VI menor de 1. Vena cava superior izquierda persistente drenando al seno coronario. No se visualiza vena cava superior derecha en este estudio. Aorta torácica de calibre normal, con placas de ateroma parcialmente calcificadas parietales. No se identifica adenopatías mediastínicas, hiliares ni axilares. Vía aérea principal permeable. No se observa focos de condensación. Atelectasias subsegmentarias en lóbulo medio y lóbulos inferiores. Quiste pulmonar subpleural en el lóbulo superior derecho de 13 mm, inespecífico. No se observa nódulos pulmonares sospechosos. Esqueleto torácico sin lesiones destructivas.
IMPRESIÓN: Sin evidencias de tromboembolismo pulmonar. Leve dilatación ventricular izquierda. Vena cava superior izquierda persistente.